TC de tórax
Hallazgos: Árbol traqueo-bronquial principal permeable. Pulmones adecuadamente insuflados, sin imágenes de condensación ni nódulos. Superficies pleurales y pericardio sin alteraciones. Corazón de tamaño normal. Pequeñas calcificaciones en vasos coronarios. Grandes vasos mediastínicos de trayecto y calibre normales. Placas de ateromatosis, algunas calcificadas en aorta y raíz de arteria subclavia izquierda. Linfonodos epicárdico y retrocrural izquierdo, visualizados en examen previo, sin cambios significativos. No se observa otros linfonodos mediastínicos aumentados de tamaño. Esqueleto torácico sin lesiones. Algunos cambios degenerativos en columna torácica.
Impresión diagnóstica: Examen sin signos de diseminación. Sin cambios respecto al estudio previo.